Descripción de hallazgos:
Vía aérea principal permeable. Engrosamiento difuso las paredes bronquiales y tapones mucosos en la vía aérea periférica de los lóbulos inferiores. No se observa focos de condensación ni nódulos pulmonares de aspecto sospechoso. Leve engrosamiento septal liso pulmonar bilateral de predominio basal, asociado a escasas opacidades en vidrio esmerilado peribroncovasculares. Leve derrame pleural bilateral. Grandes vasos mediastínicos de calibre normal. Escasas calcificaciones en la pared de la aorta. Corazón de tamaño normal. Calcificaciones coronarias. No se observa derrame pericárdico. Muy pequeña hernia hiatal por deslizamiento. Algunos linfonodos mediastínicos de hasta 10 mm. Linfonodo hiliar derecho de 13 mm. Sin lesiones óseas de carácter agresivo. Calcificaciones perihumerales derechas. Secuela de fracturas costales anteriores derechas.

Impresión diagnóstica:
Signos de edema pulmonar. Leve derrame pleural bilateral. Ateromatosis aortocoronaria. Muy pequeña hernia hiatal. Adenopatía hiliar derecha, inespecífica.